Tomografía computada de tórax

Hallazgos:
Árbol traqueo-bronquial principal permeable. Pulmones adecuadamente insuflados. Varios nódulos pulmonares sólidos, algunos de ellos con vidrio esmerilado periférico, de hasta 9 mm, de distribución aleatoria y bilateral. A modo ejemplo, el de mayor tamaño mide 9 mm, ubicado en el segmento anterior del lóbulo superior izquierdo (imagen 165). Tenues opacidades en vidrio esmerilado parcheadas de distribución peribroncovascular y periférica, de predominio derecho. Engrosamientos pleuroparenquimatosos biapicales, de aspecto secuelar. No se identifica derrame pleural ni neumotórax. Corazón de tamaño normal, sin derrame pericárdico. Grandes vasos mediastínicos de trayecto y calibre normales. Ateromatosis aórtica. No se observan linfonodos mediastínicos ni axilares aumentados de tamaño. Esqueleto torácico sin lesiones infiltrativas ni traumáticas. En las porciones visibles del abdomen se identifica un cálculo de 4 mm en el grupo calicial renal superior a izquierda, no obstructiva, y múltiples lesiones hepáticas focales hipodensas de hasta 24 mm.

Impresión:
Pequeños nódulos pulmonares de distribución aleatoria, asociado a opacidades en vidrio esmerilado, lo que pudiese estar en contexto de la patología de base. Ateromatosis aórtica. Nefrolitiasis izquierda no obstructiva. Lesiones hepáticas focales que pudiesen tener naturaleza quística.